Tomografía computada de tórax

Hallazgos:
Vía aérea principal permeable. No se observa focos de condensación. Pequeños nódulos pulmonares izquierdos, menores de 4 mm. No se observa derrame pleural. Grandes vasos mediastínicos de calibre y trayecto conservados, con algunas placas de ateromas calcificados parietales aórticas. Corazón de tamaño normal. Linfonodos periesofágicos de hasta 6 mm. Linfonodo hiliar derecho de 6 mm. Hernia hiatal por deslizamiento con fondo gástrico ascendido al tórax.

Impresión:
Ateromatosis cálcica aórtica leve. Hernia hiatal por deslizamiento.